Descripción de hallazgos: Vía aérea principal permeable, con algunas secreciones en el lumen de la tráquea, de paredes difusamente engrosadas. Ocupación por contenido hipodenso de los bronquios subsegmentarios del lóbulo inferior izquierdo. Moderado derrame pleural bilateral, algo mayor a izquierda. A derecha, el derrame presenta algunos contornos convexos. Atelectasia de gran parte de del lóbulo inferior izquierdo y parcial del lóbulo inferior derecho. Tenue vidrio esmerilado bilateral perihiliar asociado a leve engrosamiento septal liso. No se observa focos de condensación ni nódulos de aspecto sospechoso. Grandes vasos mediastínicos de calibre conservado. Extensas calcificaciones parietales aórticas, en troncos supraaórticos y en arterias coronarias. Corazón aumentado de tamaño. Leve derrame pericárdico. No se observa adenopatías mediastínicas. Catéter central yugular izquierdo con extremo distal en vena cava superior. Aumento de densidad del tejido adiposo subcutáneo de la pared toracoabdominal compatible con edema. No se observa lesiones óseas destructivas. Grandes imágenes quísticas renales bilaterales y esplénica.
Impresión diagnóstica: Moderado derrame pleural bilateral, a derecha con algunos signos de loculación. Leve derrame pericárdico. Algunos signos de congestión pulmonar. Atelectasia de lóbulos inferiores, mayor a izquierda. Cardiomegalia. Ateromatosis aortocoronaria.